TC de tórax
Hallazgos: Se logra adecuado contraste a nivel de arteria pulmonar y ramas segmentarias. No se observan defectos de llene sugerentes de trombos. Arteria pulmonar a nivel de la bifurcación de calibre normal. Corazón aumentado de tamaño, sin desviación de septo y con relación VD/VI menor a 1. Grandes vasos mediastínicos de trayecto y calibre normal. pacas ateromatosas calcificas aorticas. Árbol tráqueo-bronquial principal permeable. Opacidades reticulares bibasales periféricas asociados a bronquiolectasias por tracción, sin panalización. N o se observan imágenes de condensación. No se observa derrame pleural. No se observa linfonodos mediastínicos aumentados de tamaño. No se observan lesiones óseas destructivas.
Impresión diagnóstica: Examen negativo para tromboembolismo pulmonar. Los hallazgos descritos a nivel de ambas bases son compatibles con cambios flibróticos, de patrón no caracteristico